TOMOGRAFÍA COMPUTADA DE TÓRAX

HALLAZGOS:
Traquea y bronquios principales permeables. Compromiso pulmonar difuso caracterizado por panalización cortical de predominio en lóbulos inferiores, opacidad es reticulares gruesas, bronquiectasia por tracción y disminución del volumen pulmonar. No observo áreas de consolidación. El corazón de tamaño normal. Ganglios aumentados de tamaño en la región paratraqueal y subcarinal y algunos ganglios calcificados en el hilio pulmonar izquierdo. La aorta torácica es de calibre normal. No hay derrame pleural ni pericárdico, tampoco neumotórax.

IMPRESIÓN DIAGNÓSTICA:
Enfermedad pulmonar difusa fibrosa de patrón consistente con UIP. Ateromatosis aórtica. Adenopatías mediastínicas, como es habitual de ver en estos casos.